HALLAZGOS: Examen con artefacto de movimiento que degrada la calidad de la imagen. Árbol traqueo-bronquial principal permeable. Pulmones adecuadamente insuflados, sin imágenes de condensación. Nódulo pulmonar de 4 mm en el segmento basal lateral del LII, sin cambios respecto a examen previo. Derrame pleural laminar bilateral. Corazón de tamaño normal. No se observa derrame pericárdico. Reflujo de contraste a venas hepaticas. Grandes vasos mediastínicos de trayecto y calibre normales. Linfonodos mediastínicos e hiliares de tamaño conservado. Esqueleto torácico sin lesiones.
IMPRESIÓN DIAGNÓSTICA: Nódulo pulmonar izquierdo, estable respecto a control del año 2011, posiblemente benigno. Derrame pleural laminar bilateral.